Tomografía computada de tórax

Descripción de hallazgos:
Derrame pleural.derecho de leve cuantía. Su densidad es alta, por lo que posiblemente tiene contenido hemático. Presenta algunas burbujas de gas en su espesor. En el tercio medio de este hemitórax se observa además una imagen de hematoma extrapleural que mide aproximadamente 10 cm en el eje antero posterior y 3.5 cm de diámetro transverso. Se aprecia un drenaje pleural cuyo extremo distal se ubica dentro de la cavidad pleural. Enfisema subcutáneo de la pared torácica derecha. Imágenes de enfisema paraseptal y pequeñas bulas en el vértice de ambos lóbulos superiores. Banda atelectásica basal derecha en relación al derrame y al hematoma extrapleural. Pulmón izquierdo sin alteraciones significativas. El árbol traqueo bronquial principal se observa permeable. Cámaras cardíacas de tamaño normal. No se observa alteración de los grandes vasos mediastínicos. No observo linfonodos mediastínicos aumentados de tamaño salvo algunos subcarinales de aproximadamente 10 mm de diámetro.

Impresión:
Derrame pleural derecho de contenido hemático. Hematoma extrapleural.